TC DE TÓRAX

HALLAZGOS:
Árbol tráqueo-bronquial principal permeable. Grandes vasos mediastínicos de trayecto y calibre normales. Aorta ascendente mide 32mm, y su porción descendente alcanza los 26mm. Tronco de arteria pulmonar mide 35mm. Calcificaciones parietales Aorticas. Atelectasia lingular inferior. Nódulo en vidrio esmerilado, de bordes definidos de 6 mm. en segmento posterior de LSD. Nódulo de similares características, de 5 mm en segmento anterior de LSD. Nódulo de 2mm en segmento apical del mismo lóbulo. Nódulo de 5 mm en el segmento basal lateral del LII. No se observa derrame pleural. Linfonodo paratraqueal derecho aumentado de tamaño. Corazón aumentado de tamaño. Prótesis valvular mitral. Suturas esternales sin evidencia de fractura.

IMPRESIÓN:
Pequeños nódulos pulmonares de naturaleza indeterminada. Linfonodo mediastínico aumentado de tamaño. Atelectasia lingular inferior. Cardiomegalia y aumento de calibre de la arteria pulmonar. Prótesis valvular. Aterosclerosis aortica.